TC de tórax

Descripción de hallazgos:
Examen técnicamente adecuado, con buena opacificación de la arteria pulmonar y sus ramas. No se observan defectos de llene en el árbol arterial pulmonar compatibles con trombos. Tronco de la arteria pulmonar de 27 mm de diámetro. Cámaras cardiacas de tamaño conservado, con relación VD/VI < 1. Grandes vasos mediastínicos sin alteraciones. Extensas calcificaciones marginales de la aórtico y aorta descendente. Adenopatías hiliares derechas de hasta 12 mm. Derrame pleural bilateral, severo a derecha y moderado a izquierda. Árbol traqueo-bronquial principal permeable, con engrosamiento de las paredes bronquiales. Múltiples nódulos pulmonares (más de 20) en ambos pulmones, los mayores de 25 mm en el lóbulo superior derecho y 20 mm en el lóbulo inferior izquierdo. Atelectasia de prácticamente todo el lóbulo inferior derecho y segmentos posteriores del lóbulo inferior izquierdo. Lesión esclerótica del cuerpo de L1.

Impresión:
Examen sin evidencias de tromboembolismo pulmonar. Múltiples nódulos pulmonares en el contexto clínico de la paciente puede corresponder a metástasis. Derrame pleural bilateral. Atelectasia del lóbulo inferior derecho y segmentos posteriores del lóbulo inferior izquierdo. Lesión focal esclerótica de L1 que puede corresponder a implante secundario